Hallazgos:
Árbol traqueo-bronquial principal permeable. No se observa focos de condensación ni nódulos sospechosos. Atelectasias pasivas en lóbulos inferiores. Leve derrame pleural bilateral, de menor cuantía que en estudio previo. Persiste realce de las hojas pleurales y engrosamiento nodular. No se observa derrame pericárdico. Corazón de tamaño normal. Arteria pulmonar mide 31 mm. Resto de grandes vasos mediastínicos de trayecto y calibre normales. No se observa linfonodos mediastínicos aumentados de tamaño. Esqueleto torácico sin lesiones traumáticas ni destructivas. Reservorio de quimioterapia en región pectoral derecha con catéter con extremo distal en vena cava superior. Nódulos tiroideos derechos hasta 11 mm.

Impresión:
Leve derrame pleural bilateral, de menor cuantía que en estudio previo. Engrosamiento nodular de la pleura sin cambios. Atelectasia de los lóbulos inferiores. Nódulos tiroideos de pequeño tamaño, sin cambios.